Informe de TC de tórax

Hallazgos:
Examen realizado sin medio de contraste endovenoso. Artefacto de movimiento respiratorio y adquisición en espiración. Vía aérea principal permeable. Engrosamiento septal y del intersticio axial bilateral asociado algunas opacidades en vidrio esmerilado de distribución en parche. Derrame pleural bilateral moderado, mayor a derecha. El derrame derecho es de mayor cuantía que en examen previo y se distribuye en forma homogénea, sin signos de loculación. El derrame izquierdo ha disminuido significativamente de cuantía, determinando atelectasia de la língula y gran parte del lóbulo inferior izquierdo. Tronco arterial pulmonar aumentado de calibre hasta 32 mm. Restantes vasos mediastínicos de calibre conservado, con calcificaciones parietales aórticas y en troncos supraaórticos. Corazón aumentado de tamaño, con crecimiento la aurícula izquierda. Severo derrame pericárdico, de mayor cuantía que en examen previo, con un bolsillo posterior izquierdo de aproximadamente 24 mm. Prótesis valvular mitral. Calcificaciones coronarias. Linfonodos mediastínicos prevasculares, paratraqueales superiores e inferiores bilaterales, subaórticos, subcarinales e hiliares derechos aumentados de tamaño hasta 14 mm en el eje menor, de mayor tamaño que en examen previo. Aumento de densidad y leve cantidad de líquido en mediastino anterior, de aspecto postquirúrgico. No se observa colecciones mediastínicas. Electrodos epicárdicos. Alambres de esternotomía continuos. Han aparecido áreas de osteólisis en relación a la esternotomía a nivel del manubrio y tercio proximal del cuerpo del esternón, con aumento de volumen y densidad de las partes blandas adyacentes. Esqueleto torácico sin lesiones infiltrativas.

Impresión:
Derrame pleural bilateral, a derecha moderado y de mayor cuantía y a izquierda de menor cuantía que en examen previo. Atelectasia de língula y lóbulo inferior izquierdo. Severo derrame pericárdico. Signos de edema pulmonar. Adenopatías mediastínicas e hiliares derechas, de mayor tamaño. Los hallazgos descritos a nivel de la esternotomía pueden traducir osteomielitis. Aumento de calibre del tronco arterial pulmonar. Ateromatosis aortocoronaria y de troncos supraaórticos.